TC de tórax

Descripción de hallazgos:
Traquea y bronquios principales permeables. Opacidades reticulares subpleurales en lóbulos superior derecho y medio, con algunas bronquiolectasias por tracción y disminución del volumen pulmonar. No se observan imágenes de condensación. Bandas atelectásicas en lóbulo superior izquierdo, medio y bibasales. Nódulo de 2 mm en segmento anterior del LSI (imagen 71) Nódulo calcificado de 3 mm en el segmento anterior del LSD, benigno. Imagen quística de 5 mm en el segmento apical del lóbulo superior derecho, inespecífica. No se observa derrame pleural. Linfonodos mediastínicos menores de 10 mm. Grandes vasos mediastínicos de trayecto y calibre normal. Placas parietales calcificadas aorticas y de vasos supraaorticos. Corazón de tamaño normal. Esqueleto torácico sin lesiones sustitutivas. Clips metálicos y pequeñas calcificaciones en regiones mamarias.

Impresión:
Escasos cambios fibróticos pulmonares derechos, posiblemente residuales. Pequeño nódulo pulmonar izquierdo de naturaleza indeterminada. Ateromatosis aortica y de vasos supra aorticos.